TC de tórax
Hallazgos: Vía aérea principal permeable. No se observa imágenes de condensación. Los dos nódulos pulmonares sólidos en el segmento basal anterior del lóbulo inferior derecho no presentan variaciones de tamaño, miden 5 mm (imágenes 162 y 235). Otro nódulo bien definido en el segmento apical del lóbulo superior derecho de 5 mm, también sin cambios (91). No se observa nuevos nódulos pulmonares. Superficies pleurales y pericardio sin alteraciones. Vasos mediastínicos de trayecto y calibre conservados. No se observa linfonodos mediastínicos aumentados de tamaño. Reservorio de quimioterapia sobre el músculo pectoral mayor derecho con extremo distal de catéter en vena cava superior. Esqueleto torácico sin alteraciones traumáticas ni infiltrativas.
Impresión: Nódulos pulmonares derechos sin variaciones respecto a estudio previo.